TC de tórax
Descripción de hallazgos: Vía aérea principal permeable. No se observa focos de condensación ni nódulos pulmonares sospechosos.. Bandas atelectásicas bibasales. Ya no se observa derrame pleural. Grandes vasos mediastínicos de calibre conservado. Corazón de tamaño normal. Extensas calcificaciones en arterias coronarias. Stent en arteria coronaria DA. No se observa linfonodos mediastínicos aumentados de tamaño. Pequeños nódulos hipodensos tiroideos bilaterales. Pequeña hernia hiatal por deslizamiento. Alteración difusa de la densidad ósea y secuelas de fracturas costales bilaterales, la mayoría con componente de partes blandas asociado, que han aumentado de tamaño respecto a estudio previo, por ejemplo la lesión del arco posterior de la sexta costilla ahora mide hasta 15 mm, medía 10 mm y la lesión adyacente al manubrio esternal aumentó de 19 a 24 mm.
Impresión: Compromiso óseo en contexto de mieloma, con aumento de tamaño de las lesiones de partes blandas. Resolución del derrame pleural. Ateromatosis aortocoronaria. Pequeños nódulos tiroideos.